TC DE TÓRAX
DESCRIPCIÓN DE HALLAZGOS: Árbol traqueo-bronquial principal permeable. Pulmones adecuadamente insuflados con opacidades de vidrio esmerilado parcheadas, bilaterales y difusas que compromete en todo los lóbulos pulmonares, tanto un centrolobulillares como sub-pleurales, alguna de ellas de morfología redondeada. Atelectasias en banda y lineales en ambos lóbulos inferiores, língula y segmento posterior de lóbulo superior derecho. No se identifican nódulos pulmonares mayores 5 mm de diámetro. No se observa derrame pleural. Pericardio fino. Corazón de tamaño normal. Grandes vasos mediastínicos de trayecto y calibre normales. Linfonodos aumentado de tamaño pre-vascular de 10 mm de diámetro y sub-carinal de 14 mm diámetro. Esqueleto torácico sin lesiones traumáticas ni infiltrativas evidentes.
IMPRESIÓN: Neumonía multifocal con hallazgos sospechosos de COVID 19. Adenopatía prevascular y subcarinal.